INFORME DE TC DE TÓRAX

HALLAZGOS:
Traqueotomía in situ. Tubo enteral con extremo distal en duodeno. Tráquea y bronquios principales parcialmente permeables, con algunas impactaciones mucosas en su interior. No se observan focos de consolidación, ni nódulos pulmonares mayores a 4mm. Leve engrosamiento bronquial. Opacidades lineales de aspecto atelectásico en las bases pulmonares. Vidrio esmerilado bilateral, adyacentes al intersticio axial y en zonas dependientes de gravedad. Superficie pleural y pericárdica sin alteraciones. Grandes vasos mediastínicos de grosor y trayecto normal. Corazón en tamaño límite superior normal. No se observan linfonodos aumentados de tamaño. Esqueleto torácico sin lesiones traumáticas ni infiltrativas.

IMPRESIÓN:
Examen sin hallazgos que sugieran condensación pulmonar. Opacidades en vidrio esmerilado bilateral que pueden corresponder a hipoinsuflación o algún grado de redistribución vascular.